TC DE TÓRAX
HALLAZGOS: Vía aérea principal permeable. No se observa focos de condensación. No se identifica nódulos pulmonares sospechosos. Leve derrame pleural derecho y laminar izquierdo. Grandes vasos mediastínicos permeables y de calibre conservado. Corazón de tamaño normal. Leve derrame pericárdico. Linfonodos cervicales inferiores, paratraqueales inferiores derechos, subcarinales e hiliares bilaterales aumentados de tamaño hasta 14 mm. Esqueleto torácico sin lesiones de tipo infiltrativo.
IMPRESIÓN: Adenopatías cervicales inferiores, mediastínicas e hiliares bilaterales. Leve derrame pleural derecho y laminar izquierdo. Leve derrame pericárdico.